Tomografía computada de tórax
Hallazgos: Tráquea y bronquios principales permeables y de calibre normal. Enfisema centro lobulillar asociado a la presencia de imágenes quísticas intrapulmonares, la mayor de ellas de 1.7 cm ubicado en el lóbulo inferior izquierdo. En ambos pulmones se observa opacidades lineales subpleurales, asociado a tenue aumento de densidad en vidrio esmerilado algo más destacado en las regiones posteriores de los lóbulos inferiores y lóbulo superior derecho con aspecto de una leve enfermedad intersticial. No se observan focos de condensación. Superficies pleurales normales. No observo nódulos pulmonares. Grandes vasos de configuración y calibre conservado. Ateromatosis aórtica y de arterias coronarias. Corazón de tamaño normal. No se observa linfonodos hiliares o mediastínicos aumentados de tamaño. Glándulas suprarrenales normales.
Impresión diagnóstica: Enfisema pulmonar. Signos de leve enfermedad pulmonar intersticial difusa. Ateromatosis aórtica y de arterias coronarias.